TC de tórax

Descripción de hallazgos:
Árbol traqueo bronquial principal permeable y de calibre conservado. No se observan focos de condensación. Pequeño nódulo de 5 mm en relación a la cisura menor y engrosamiento subpleural posterior derecho de 4 mm, sin cambios respecto a estudio previo, probablemente benignos. Pericardio sin alteraciones. Corazón de tamaño normal. Calcificaciones en arterias coronarias. Grandes vasos mediastínicos de calibre y trayectos habituales. Calcificaciones parietales aórticas. No se identifican linfonodos mediastínicos aumentados de tamaño. Esqueleto torácico sin lesiones infiltrativas.

Impresión:
Ateromatosis aórtica-coronaria. Pequeña imagen nodular en la cisura menor y subpleural posterior derecha, sin cambios, probablemente benignos.